INFORME DE TC DE TÓRAX
DESCRIPCIÓN DE HALLAZGOS: Se observa defecto de llene en arteria segmentaria del LII. Arteria pulmonar a nivel de la bifurcación de calibre normal (16mm). Cámaras cardiacas de tamaño normal, sin desviación de septo y con relación VD/VI menor a 1. Árbol tráqueo-bronquial principal permeable. Grandes vasos mediastínicos de trayecto y calibre normal. Aorta con múltiples calcificaciones parietales. Pulmones bien insuflados. En el lóbulo medio se observan bronquiectasias cilindricas, asociadas a nódulos centrolobulillares que parecen corresponder a impactación mucosa. Hay otros nódulos de mayor tamaño periféricos que pueden tener mismo origen. Condensación periférica en el lóbulo inferior derecho. Leve derrame pleural bilateral. Atelectasia del segmento medial del LII, en relación a gran herniacion del fondo gástrico. No se observa linfonodos mediastínicos aumentados de tamaño.
IMPRESIÓN: Tromboembolismo pulmonar segmentario basal derecho, sin signos de sobrecarga ventricular derecha. Bronquiectasias cilíndricas en el lóbulo medio. Hernia hiatal.